Tomografía computada de tórax
Descripción de hallazgos: Se obtuvo representación del territorio de la arteria pulmonar pulmonar y sus ramas, con moderado contraste y artefactos de movimiento respiratorio, en estas condiciones no se identifica imagen de tromboembolimo al evaluar hasta el nivel subsegmentario. El tronco de la arteria pulmonar tiene un calibre dentro de límites normales (23 mm). Corazón de tamaño normal. No hay dilatación del ventrículo derecho. Atelectasia pasiva de compresiva del lóbulo inferior izquierdo. Derrame pleural bilateral mayor a izquierda. Aorta torácica de calibre normal, sin evidencias de disección ni hematoma mural. Existe una colección hidroaérea entorno al esófago distal, cercano a línea de sutura quirúrgica, mal delimitada, que mide unos 5 x 4.4 cm. Sonda enteral por esófago torácico con extremo distal dirigido al abdomen. No observo neumotórax.
Impresión: Sin evidencia de tromboembolismo. Colección hidroaérea cercana al plano de sutura, entorno al esófago distal.